Informe de TC de tórax

Hallazgos:
Suturas metálicas de estereotomía continuas. Árbol traqueo bronquial principal permeable. Pequeñas bronquiectasias a nivel del segmento anterior del lóbulo superior derecho. Focos de opacidades reticulares con engrosamiento intersticial inter e intra-lobulillar, asociado a áreas de vidrio esmerilado a nivel del segmento anterior del lóbulo superior derecho, segmento medial del lóbulo medio, segmento basal posterior de ambos lóbulos inferiores. Su distribución es periferica y peribroncovascular. Opacidades nodulares en árbol en brote en segmentos anterior de lóbulo superior derecho y del lóbulo superior izquierdo. Múltiples pequeños nódulos pulmonares de 3 mm en el segmento apical del lóbulo superior derecho, de 7 mm en el segmento posterior del lóbulo superior derecho de 4 mm en el segmento anterior del lóbulo superior derecho de 3 mm en la periferia del segmento anterior derecho de 7 mm en el segmento superior del lóbulo inferior derecho de 8 mm y 4 mm en el segmento lateral del lóbulo medio de 3 mm en el segmento basal posterior del lóbulo inferior izquierdo, de 3 mm en el segmento basal antero medial del lóbulo inferior izquierdo de 4 mm en el segmento basal, lateral del lóbulo inferior izquierdo de 4 mm en el segmento basal lateral del lóbulo inferior izquierdo de 4 mm en el segmento superior del lóbulo inferior izquierdo de 5 mm en el segmento superior del lóbulo inferior izquierdo de 5 mm en el segmento inferior lingular. No se observan signos de derrame pleural ni neumotórax. Grandes vasos mediastínicos de calibre y trayecto conservado. Se observan algunas calcificaciones a nivel de coronario. Corazón de tamaño conservado. No se evidencian linfonodos aumentados de tamaño a nivel mediastínico ni hiliar.

Impresión:
Elementos de enfermedad intersticial parcheados de predominio periférico y mayor hacia las bases, de aspecto inespecífico. Por su distribución pudiera corresponder neumonía organizada en fase de resolucion, como manifestación de toxicidad a drogas. Signos de enfermedad de vía aérea pequeña. Pudiera corresponder a impactacion mucosa o bronquiolitis. Nódulos pulmonares de naturaleza indeterminada. Ateromatosis cálcica coronaria.